Hallazgos:
Arbol tráqueo bronquial principal permeable. Múltiples imágenes de relleno alveolar y áreas de vidrio esmerilado en parche de distribución subpleural y peribronco vascular, asociado a dilatación de bronquios segmentarios y subsegmentarios en relación a estos focos de condensación. Algunos engrosamientos septales nódulos centro-lobulillares. Nódulos pulmonares bien delimitados ubicados en segmento apical el lóbulo superior derecho parcialmente calcificado y segmento basal lateral del lóbulo inferior izquierdo de 5 y 6 mm. respectivamente. Nódulos subpleural adherido a cisura mayor de 3 mm. en lóbulo inferior izquierdo. No se observa derrame pleural ni neumotórax. La aorta ascendente mide 25 mm. El tronco de la arteria pulmonar mide 21 mm Adenopatías mediastínicas mal delimitadas paratraqueales derechas izquierdas subcarinales e hiliares izquierdas, la mayor de ellas de hasta 14 mm. Linfonodos axilares bilaterales de hasta 11 mm. Corazón de tamaño normal. Leve derrame pericárdico. Reservorio y catéter de quimioterapia subclavio izquierdo con extremo distal en tronco venoso braquio cefálico izquierdo. Pequeña lesión lítica a nivel de L1, con trabéculas en su interior, compatible con hemangioma.

Impresión diagnóstica:
Múltiples opacidades de relleno alveolar en parche, que plantean neumonia organizada o compromiso pulmonar de enfermedad de base. Nódulos pulmonares sin cambios significativos con respecto a examen previo. Adenopatías mediastínicas y axilares.